TC de tórax

Descripción de hallazgos:
Árbol traqueo bronquial principal permeable. Nódulo de 6 mm de diámetro paracisural en el lóbulo medio. Nódulo periférico de 3 mm de diámetro en el segmento medial del lóbulo medio. Nódulo de 5 mm de diámetro perifrérico, en el segmento basal lateral del lóbulo inferior derecho. Nódulo de 5 mm de diámetro en el segmento basal lateral del lóbulo inferior izquierdo periférico. No han variado con respecto a TAC previo. Las estructuras vasculares mediastínicas no presentan alteraciones. No se observa linfonodos mediastínicos aumentados de tamaño. Cámaras cardíacas de tamaño normal. No se observa derrame pleural. No se observa derrame pericárdico.

Impresión diagnóstica:
Pequeños nódulos pulmonares de naturaleza indeterminada estables en tamaño.